Tomografía computada de tórax

Hallazgos:
Árbol traqueobronquial principal permeable. Divertículo traqueal superior derecho de 4 mm, no complicado. En el campo pulmonar derecho se identifican numerosas opacidades nodulares pulmonares en vidrio esmerilado y algunos de densidad mixta, de contornos mal definidos y de ubicación predominante peribronquial y otros subpleurales. Estas opacidades nodulares se observan en mayor número en el lóbulo medio. Existen también algunos nódulos peribronquiales en el lóbulo inferior izquierdo a nivel de la bifurcación de los bronquios. La opacidad de mayor tamaño mide aproximadamente 26 mm (imagen 147) y es de ubicación peribronquial en el segmento medial del lóbulo medio. No se observan focos de condensación. Disminución de volumen y bandas atelectásicas subsegmentarias del lóbulo inferior izquierdo. Derrame laminar pleural derecho. Pigtail. de drenaje pleural en base pulmonar izquierda. Bandas parenquimatosas basales izquierdas, que pueden estar en contexto de cambios post drenaje pleural. Lesión sólida con densidad de partes blandas y realce homogéneo, localizada en el mediastino posterior, ventral al aspecto anterior de los cuerpos vertebrales de T2-T12, que se extiende desde el origen de la arteria subclavia izquierda hasta el diafragma, rodeando la aorta torácica y sus ramas intercostales . Esta lesión masiforme impresiona no estenosar la aorta descendente ni sus ramas, desplaza el esófago levemente y se extiende hacia la superficie pleural parietal en situación paravertebral bilateral. No se identifica un claro plano de clivaje adiposo con el esófago adyacente. Algunos linfonodos hiliares bilaterales de hasta 10mm. Corazón de tamaño normal, sin derrame pericárdico. Nódulos tiroideos bilaterales de hasta 9 mm. Alteración difusa de la densidad de los cuerpos vertebrales torácicos y cervicales.

Impresión diagnóstica:
Lesión masiforme en mediastino posterior que margina la aorta descendente, de naturaleza indeterminada. Considerar un síndrome linfoproliferativo. Nódulos pulmonares mixtos y en vidrio esmerilado pulmonares derechos, que por su distribución pueden corresponder también a compromiso linfoproliferativo o ser de origen inflamatorio infeccioso. Leve derrame pleural derecho. Nódulos tiroideos.